Hallazgos: Ascenso gástrico. Amplia solución de continuidad de la pared gástrica en su tercio superior, comunicada a extensa colección hidroaérea de aproximadamente 12 cm de longitud y 3 cm de diámetro, adyacente al lado derecho del estómago ascendido. El extremo craneal de la colección rodea el estómago ascendido y el gas diseca hacia planos cervicales. Derrame pleural izquierdo de moderada cuantía, loculado. Drenaje pig tail en el seno costofrénico posterior izquierdo. Drenaje pleural derecho con su extremo distal en tercio medio. En el seno costofrénico posterior derecho se observan pequeños lóculos de derrame pleural. Neumotórax derecho leve. Condensación y atelectasia del lóbulo medio. Corazón de tamaño normal. Pericardio fino. Enfisema de partes blandas en pared torácica derecha.
Impresión diagnóstica: Ascenso gástrico con fístula en su extremo proximal y formación de extensa colección mediastínica. Derrame pleural izquierdo loculado.